TC de tórax

Hallazgos:
Vía aérea principal permeable. Material de sutura en la región apical del pulmón izquierdo. No se observa focos de condensación ni nódulos pulmonares sospechosos. Pequeñas imágenes quísticas pulmonares subpleurales en el ápice pulmonar derecho de hasta 9 mm. No se observa derrame pleural ni neumotórax. Grandes vasos del mediastino permeables y de calibre normal. Corazón de tamaño normal. No se observa derrame pericárdico. No se identifica adenopatías hiliares ni mediastínicas. Esqueleto torácico sin lesiones.

Impresión:
Pequeñas imágenes cistoídeas pulmonares apicales derechas. Resto del examen sin hallazgos significativos.